TC de tórax
Hallazgos: Árbol tráqueo-bronquial principal permeable. Leve enfisema pulmonar. Engrosamiento de paredes bronquiales bilaterales, hallazgo inespecífico. Pulmones sin imágenes de condensación ni nódulos mayores de 4 mm. No se observa derrame pleural. No se observa linfonodos mediastínicos aumentados de tamaño. Corazón de tamaño normal. Calcificaciones arterias coronarias. Grandes vasos mediastínicos de trayecto y calibre normal. Calcificaciones parietales aórticas. Esteatosis hepática como hallazgo incidental.
Impresión: Leve enfisema pulmonar. Ateromatosis cálcica de la aorta y arterias coronarias.